TC de tórax
Descripción de hallazgos: Árbol traqueo-bronquial principal permeable. Pulmones sin imágenes de condensación ni nódulos. Superficies pleurales y pericardio sin alteraciones. Corazón de tamaño normal. Severa ateromatosis cálcica en todos los territorios coronarios. La medición del calcio coronario es de 2710 UA (percentil >90). Grandes vasos mediastínicos de trayecto y calibre normales. No se observan placas de ateroma en la aorta ascendente. Placa calcificada marginal en el arco aórtico distal. No se observan linfonodos mediastínicos aumentados de tamaño. Esqueleto torácico sin lesiones traumáticas ni infiltrativas evidentes. Disminución difusa de la densidad del parénquima hepático compatible con infiltración grasa.
Impresión: Ateromatosis aórtica y coronaria. Esteatosis hepática.